Informe de TC de tórax

Hallazgos:
Árbol tráqueo-bronquial principal permeable, con algunas secreciones en bronquio fuente derecho. Engrosamiento bilateral de paredes bronquiales. Bronquiectasias cilíndricas en lóbulo superior derecho, lóbulo medio. Enfisema pulmonar severo homogéneo, con múltiples bulas especialmente en lóbulos inferiores, algunas presentan un escaso contenido liquido La lesión del lóbulo inferior derecho se ha resuelto parcialmente, actualmente representada por una banda parenquimatosa sin componente cavitaria ni imagen de aspergiloma. El parénquima pulmonar no comprometido por enfisema presenta aumento de la densidad en "vidrio esmerilado" difuso, lo que es más evidente que en estudio previo. Opacidad nodular sólida de 23 mm en el segmento ápico-posterior LSI (imagen 25), sin cambios. Leve derrame pleural bilateral, no evidente en estudio previo. Derrame pericárdico de leve cuantía. Corazón de tamaño normal. Ateromatosis cálcica de arterias coronarias. Tronco de la arteria pulmonar aumentado de tamaño a 37 mm. Catéter venoso central subclavio izquierdo con extremo distal en vena cava superior. Aorta torácica de calibre normal, calcificación leve del arco. Linfonodos periesofágicos y subcarinales de hasta 16 mm, estables, han aumentado de tamaño en los de ubicación paratraqueal superiores derechos de hasta 11 mm. En el esqueleto torácico no se observan lesiones traumáticas ni destructivas. Disminución de densidad del parénquima hepático compatible con infiltración grasa.

Impresión:
Enfisema pulmonar severo. Aumento de la atenuación del parénquima remanente en vidrio esmerilado, entre los diagnósticos diferenciales considerar infección por germen oportunista. La imagen de aspergiloma en lóbulo inferior derecho se ha resulto parcialmente. Leve derrame pericárdico y pleural bilateral, no evidentes en estudio previo. Signos de hipertensión pulmonar. Opacidad nodular en lóbulo superior izquierdo sin cambios. Linfonodos mediastínicos aumentados de tamaño, de aspecto reactivo.